Informe de TC de tórax

Hallazgos:
Árbol tráqueo-bronquial principal permeable, con dilatación de la traquea y bronquios fuentes asociado a calcificaciones parietales. Extensas opacidades reticulares y en vidrio esmerilado bilaterales difusas de predominio peribroncovascular y periférico, sin una gradiente ápico basal, asociado a bronquiolectesias por tracción y áreas de panalización, mayor en lóbulos superiores. Se observa algunos opacidades focales en vidrio esmerilado parcheadas bilaterales, la cuales pueden estar en contexto inflamatorio - infeccioso. No se observan condensaciones ni derrame pleural. Adenopatías paratraqueales derechas inferiores y subcarinales de hasta 12 mm. Corazón de tamaño normal. Dilatación aneurismática de la aorta ascendente, mide 45 mm. Resto de grandes vasos mediastínicos de calibre y trayecto normal. Placas ateromatosas calcificadas aorto coronarias y calcificaciones en plano valvular aórtico No observa lesiones óseas traumáticas no destructivas.

Impresión diagnóstica:
Signos de enfermedad pulmonar difusa con elementos de fribrosis. Correlacionar con antecedentes. Las opacidades focales parcheadas en vidrio esmerilado pueden estar en contexto de sobreinfección. Controlar Adenopatías mediastínicas. Dilatación aneurismática de la aorta ascendente. Ateromatosis cálcica aorto coronaria.